TC de tórax

Hallazgos:
Vía aérea principal permeable. Pequeños nódulos de 2 en el segmento apical del LSD y de 3 mm en la língula (imágenes 43, 133 y 142). No se identifica focos de condensación. Superficies pleurales y pericardio sin alteraciones. Corazón de tamaño normal. Grandes vasos mediastínicos de trayecto y calibre normales. No se observan linfonodos mediastínicos aumentados de tamaño. Esqueleto torácico sin lesiones traumáticas ni infiltrativas evidentes.

Impresión diagnóstica:
Pequeños nódulos pulmonares bilaterales, inespecíficos.